TC de tórax

Hallazgos:
Tubo de drenaje pleural derecho ingresando por pared costal con extremo distal ubicado en la cisura menor. Árbol tráqueo-bronquial principal permeable. Grandes vasos mediastínicos de trayecto y calibre normal. Pulmones insuflados, con focos basales derechos lineales compatibles con bandas atelectásicas subsegmentarias. No se identifican imágenes de condensación. Leve derrame pleural derecho, con densidad líquida de 2 UH, asociado a algunas burbujas aéreas. No se observa derrame pleural a izquierda. Leve enfisema subcutáneo de predominio a derecha. Leve aumento del tamaño de linfonodos paratraqueales derechos, de hasta 10 mm en el eje corto. Corazón de tamaño normal.

Impresión:
Leve derrame pleural derecho. Bandas atelectásicas subsegmentarias basales derechas Leve aumento del tamaño de linfonodos paratraqueales derechos, inespecíficos.